Tomografía computada de tórax
Hallazgos: Tráquea y bronquios principales permeables. Foco de consolidación que compromete gran parte del lóbulo superior derecho. Derrame pleural bilateral algo mayor a derecha. Atelectasia pasiva de los lóbulos inferiores, asociada a focos hiperdensos en el espesor del lóbulo inferior derecho ¿calcificaciones? ¿medio de contraste?. Nódulo completamente calcificado en el segmento lateral del lóbulo medio de 6 mm, benigno. No se observa neurmotórax. Grandes vasos mediastínicos de trayecto y calibre normal, con algunas placas de ateromas calcificadas en aorta y troncos supraaórticos. Corazón aumentado de tamaño. Adenopatías mediastínicas e hiliar derecha, la mayor de 16 mm paratraqueal derecha.
Impresión diagnóstica: Neumonia del lóbulo superior derecho. Derrame pleural bilateral mayor a derecha. Atelectasia pasiva de lóbulos inferiores. Ateromatosis cálcica de aorta y troncos supraaórticos. Adenopatias mediastinicas e hiilar derecha. Cardiomegalia.